TC de tórax
Hallazgos: Tráquea y bronquios permeables, de calibre normal. Enfisema pulmonar centro-lobulillar y paraseptal mayor a los lóbulos superiores. No se observan focos de condensación ni nódulos mayores de 3 mm. Granuloma calcificado en el lóbulo medio. Escasas opacidades lineales irregulares periféricas con algunos focos fibrosos escasos. Dilatación bronquial cilíndrica en segmentos basales de ambos lóbulos inferiores y en la língula. Grandes vasos de trayecto normal. Placas de ateroma calcificada en la pared aórtica, tronco supra-aórtico y arterias coronarias. Aumento de calibre del tronco de la arteria pulmonar, mide 33 mm. Gruesas calcificaciones en el anillo de la válvula mitral. Pericardio sin alteraciones. Linfonodos hiliares y mediastínicos normales. Glándula tiroides aumentada de tamaño con un nódulo calcificado en el lóbulo derecho.
Impresión: Enfisema pulmonar. Bronquiectasias bibasales. Aumento de calibre del tronco de la arteria pulmonar sugerente de hipertensión pulmonar. Arterio-esclerosis aórtica y de arterias coronarias.